Tomografía computada de tórax

Hallazgos:
Se obtiene adecuada opacificación de arteria pulmonar y de sus ramas. Se observa defecto de llene en arteria segmentaria basal posterior del lóbulo inferior derecho. Corazón presenta relación ventrículo derecho/ventrículo izquierdo mayor a 1. Tronco de la arteria pulmonar mide 32 mm. Aorta torácica de trayecto y calibre normal. Árbol tráqueo bronquial principal permeable. Pulmones presentan extenso compromiso intersticial reticular de predominio periférico asociado a bronquiectasias por tracción, líneas reticulares intralobulillares. Hay cambios postquirúrgicos con sutura metálica en pulmón derecho. Se observan adenopatías mediastínicas paratraqueal, hiliar derecho, subcarinal y de ventana aorto pulmonar y periesofagicas, ya visibles en examen previo.

Impresión:
Examen negativo para tromboembolismo pulmonar Hallazgos sugerenetes NSIP asociado adenopatías mediastínicas.